Descripción de hallazgos: Examen técnicamente adecuado, con buena opacificación de la arteria pulmonar y sus ramas. No se observan defectos de llene en el árbol arterial pulmonar compatibles con trombos. Tronco de la arteria pulmonar es normal, mide 26 mm de diámetro. Cámaras cardiacas de tamaño conservado, con relación VD/VI < 1. Grandes vasos mediastínicos de calibre conservado, permeables. Elongación de la aorta y calcificaciones parietales en arco aórtico, vasos supra-aórticos y aorta descendente. Escasas calcificaciones válvula aórtica. Calcificaciones de las arterias coronarias. No se observan linfonodos mediastínicos aumentados de tamaño. Superficies pleurales sin alteraciones. Leve derrame pericárdico. Árbol traqueo-bronquial principal permeable. Divertículo traqueal en tercio superior lateralizado a derecha sin signos de complicación. No se observan imágenes de condensación ni nódulos sospechosos. Moderado enfisema centrolubulillar asociado a algunos quistes, el mayor de ellos en el segmento posterior del lóbulo superior derecho de 10mm, con una fina pared. Se identifican dos opacidades nodulares en vidrio esmerilado de hasta 11mm en el lóbulo superior izquierdo. Área mal definida en vidrio esmerilado asociado a escasas bronquielectasias e impactación mucosa distal basal derecho. Discretos cambios fibróticos pulmonares en lóbulos inferiores en relación a espondilosis dorsal. Aumento de tamaño del lóbulo tiroideo derecho asociado a algunos pequeños nódulos con calcificaciones. Nódulo suprarrenal derecho de 22mm. Dilatación de la vía biliar intra y extrahepática. Esqueleto torácico sin lesiones traumáticas ni infiltrativas evidentes.
Impresión: Examen sin evidencias de tromboembolismo pulmonar. Moderado enfisema pulmonar. Opacidades nodulares en vidrio esmerilado en el lóbulo superior izquierdo, de naturaleza indeterminada. Vidrio esmerilado bibasal que pudiera ser hipoventilatorio o inflamatorio. Ateromatosis aórtica y coronaria. Bocio tiroideo. Nódulo suprarrenal derecho. Dilatación de la vía biliar intra y extrahepática.